ANTECEDENTES:
Cáncer gástrico en estudio.

HALLAZGOS:
Vía aérea principal permeable. No se observa focos de condensación ni nódulos pulmonares mayores a 5 mm. Leve engrosamiento pleuropulmonar apical bilateral. Enfisema pulmonar bilateral de predominio paraseptal leve. Opacidades reticulares y en vidrio esmerilado subpleurales bilaterales de predominio basal, no se observa panalización ni bronquiectasias por tracción. Superficie pleural lisa, sin derrame. Grandes vasos mediastínicos permeables y de calibre normal. Corazón de tamaño conservado, con aumento de grosor de la pared del VI, especialmente en la región apical, con predominio septal. No se observa adenopatías mediastínicas. Linfonodos hiliares derechos levemente aumentados de tamaño hasta 9 mm. Esqueleto torácico sin lesiones infiltrativas. Pequeño nódulo tiroideo izquierdo de 5 mm.

IMPRESIÓN:
Signos de enfermedad pulmonar intersticial leve. Leve enfisema pulmonar. Hipertrofia ventricular izquierda. Pequeñas adenopatías hiliares derechas, inespecíficas. Pequeño nódulo tiroideo izquierdo.